TC de tórax
Hallazgos: Arbol tráqueo bronquial principal permeable. Pulmones adecuadamente insuflados. No se observan focos de condensación ni nódulos sospechosos. Nódulo alargado de 6 mm paracisural derecho, posiblemente corresponda a linfonodo intrapulmonar. Pequeño nódulo calcificado en el segmento apicoposterior de lóbulo superior izquierdo, benigno. Mínimo enfisema paraseptal en lóbulos superiores. No se observa derrame pleural ni pericárdico. Corazón de tamaño normal. Grandes vasos mediastínicos de trayecto y calibre normal. Placa de ateroma en el origen de la arteria subclavia izquierda. No se observa linfonodos mediastínicos aumentados de tamaño. No se observa lesiones óseas traumáticas ni destructivas. Como hallazgo incidental el riñón derecho se encuentra ubicado caudal y medial a la fosa lumbar derecha, con hilio orientado hacia ventral.
Impresión: Examen sin evidencias de diseminación secundaria. Mínimo enfisema pulmonar.